Informe de TC de tórax
Hallazgos: Vía aérea principal permeable. No se observan focos de condensación ni nódulos pulmonares de carácter sospechoso. Grandes vasos mediastínicos permeables y de calibre normal. Placas de ateroma parcialmente calcificadas parietales aórticas. Corazón de tamaño normal, no se observa derrame pericárdico. Sin derrame pleural ni adenopatías. No se observa lesiones óseas de carácter agresivo.
Impresión: Ateromatosis aórtica.